Descripción de hallazgos: Vía aérea principal permeable. Persisten las atelectasias redondas conocidas del lóbulo medio y lóbulo inferior derecho, las cuales no han variado significativamente. Leve derrame pleural derecho con densidad líquida (10 - 20 UH) y discreto componente en la cisura, de similar cuantía. No se identifica derrame pleural izquierdo. Se ha resuelto el neumotórax derecho. Grandes vasos mediastínicos de calibre conservado. Corazón de tamaño normal. No se observa derrame pericárdico. Várices periesofágicas sin cambios. No se identifican adenopatías mediastínicas. Linfonodos calcificados subcarinales. Ginecomastia bilateral. Cambios degenerativos en cuerpos vertebrales sin variación.
Impresión: Atelectasias redondas derechas y leve derrame pleural derecho asociado, sin cambios significativos. Se ha resuelto el neumotórax derecho.